TC de tórax
Hallazgos: Árbol traqueo-bronquial principal permeable. Pulmones sin imágenes de condensación ni nódulos. Superficies pleurales y pericardio sin alteraciones. Corazón de tamaño normal. Ateromatosis cálcica coronaria. Aorta torácica ascendente de calibre aumentado, mide 45 mm. Resto de grandes vasos mediastínicos de trayecto y calibre normales. Ateromatosis cálcica aórtica y de vasos supraaórticos. No se identifica adenopatías mediastínicas ni hiliares. No se observa lesiones óseas infiltrativas. Hemangioma del cuerpo vertebral de L2. Lesión intramuscular dorsal izquierda de densidad de tejido adiposo (-110 UH), posiblemente lipoma.
Impresión: Estudio sin evidencias de diseminación intratorácica de primario conocido. Dilatación de aorta ascendente. Ateromatosis aortocoronaria y de vasos supraaórticos.